Informe de TC de tórax

Hallazgos:
Examen muestra adecuada opacificación de la arteria pulmonar y sus ramas principales. No se observan defectos de llene en el árbol arterial pulmonar compatibles con trombos. El tronco de la arteria pulmonar mide 25 mm. Cámaras cardiacas de tamaño conservado, con relación VD/VI < 1. Grandes vasos mediastínicos de calibre y trayecto conservado. Aorta de diámetro normal. No se observan linfonodos mediastínicos aumentados de tamaño. Linfonodo hiliar derecho de 10 mm. Superficie pleural y pericardio sin alteraciones. No se observa imágenes de condensación ni nódulos. Atelectasias subsegmentarias en ambos lóbulos inferiores. Esqueleto torácico sin lesiones traumáticas ni destructivas.

Impresión diagnóstica:
Examen negativo para tromboembolismo pulmonar agudo.